TOMOGRAFÍA COMPUTADA DE TÓRAX

HALLAZGOS:
Árbol traqueo-bronquial principal permeable. Bronquiectasias cilíndricas en el segmento anterior del lóbulo superior izquierdo, con algunos tapones mucosos. Bronquiectasias asociadas a una opacidad pulmonar retráctil de 16 mm en el segmento apicoposterior de lóbulo superior izquierdo, sin cambios. Pulmones adecuadamente insuflados, sin imágenes de condensación. Nódulo sólido de 9 mm peribronquiolar en segmento apical (imagen 74) del lóbulo superior izquierdo y otros pequeños nódulos bilaterales periféricos de hasta 4 mm, sin cambios respecto al estudio comparativo. Disminución de tamaño de las adenopatías mediastínicas, a modo de ejemplo la adenopatía paratraqueal inferior izquierda mide 7 x 5 mm y previamente medía 14 x 7. Las adenopatías hiliares bilaterales no han variado significativamente de tamaño, a derecha la mayor mide 14 mm y a izquierda 8 mm. Superficies pleurales y pericardio sin alteraciones. Corazón de tamaño normal. Grandes vasos mediastínicos de calibre normal. Vena cava superior izquierda persistente drenando en el seno coronario. No se observa vena innominada. Esqueleto torácico sin lesiones destructivas. Catéter reservorio en región pectoral derecha con extremo distal de catéter insinuado en vena cava superior. Pequeña hernia hiatal por deslizamiento.

IMPRESIÓN DIAGNÓSTICA:
Disminución de tamaño de las adenopatías mediastínicas y estabilidad de las adenopatías hiliares. Nódulos pulmonares bilaterales y opacidad focal del lóbulo superior izquierdo, sin cambios respecto a estudio previo. Bronquiectasias de lóbulo superior izquierdo. Vena cava superior izquierda persistente. Pequeña hernia hiatal.